TC DE TÓRAX
DESCRIPCIÓN DE HALLAZGOS: Tráquea y bronquios principales permeables, de calibre normal. Pulmones adecuadamente insuflados. Múltiples focos en vidrio esmerilado panlobares de predominio periférico, asociado a áreas de engrosamiento septal con aspecto de empedrado y focos de consolidación pulmonar pequeños especialmente en los segmentos posteriores de ambas bases pulmonares, asociado a finas bandas atelectásicas subsegmentaria. Trazas de enfisema centrolobulillar y leve enfisema paraseptal. No se observa derrame pleural ni neumotórax. Como variante anatómica se identifica cisura de la azigos. Adenopatía paratraqueal izquierda inferior y subcarinal, de hasta 12 mm. Corazón de tamaño normal. No se observa derrame pericárdico. Grandes vasos mediastínicos de trayecto y calibre normal. Placas parietales calcificadas en aorta y vasos coronarios. Esqueleto torácico sin lesiones infiltrativas ni traumáticas evidentes. Incidentalmente se identifica esteatosis hepática.
IMPRESIÓN: Hallazgos descritos son altamanete sugerentes de neumonía por covid-19. Trazas de enfisema centrolobulillar y leve enfisema paraseptal. Adenopatías mediastínicas. Ateromatosis aortocoronaria. Esteatosis hepática.